Informe de TC de tórax

Hallazgos:
Se logra adecuada opacificación de la arteria pulmonar y sus ramas, no identificando defecto de llene sugerentes de trombos. La arteria pulmonar presenta un calibre normal, midiendo en el tronco 25 mm, con diámetro normal de ambas arterias interlobares. Restantes vasos mediastínicos de calibre normal, permeables. Las cámaras cardíacas son de tamaño normal, con una relación ventrículo derecho/ventrículo izquierdo menor a uno. No se observa dilatación de arterias bronquiales, ni patrón de mosaico en el parénquima pulmonar. Tráquea y bronquios principales permeables. Pulmón adecuadamente insuflado. Se observan pequeños nódulos de distribución centrollobuilllar, en vidrio esmerilado, en el segmento posterior del lóbulo superior derecho y en menor cuantía en el lóbulo superior izquierdo. Banda atelectásica del lóbulo medio. Pequeño engrosamiento de aspecto nodular de la pleura póstero-lateral inferior derecha, inespecífica. No se observa foco de condensación. No se observan adenopatías mediastínicas, hiliares ni parietales. No se observa derrame pleural ni pericárdico, ni neumotórax. Estructuras óseas sin hallazgos relevantes que consignar. Incidentalmente, se observa una pequeña imagen hipodensa hepática ,de 5 mm, probablemente quística.

Impresión diagnóstica:
Examen sin evidencias de hipertensión pulmonar. Nódulos centrolobulillares predominantemente en lo los lóbulos inferiores, sugerentes de bronquiolitis respiratoria secundaria al hábito tabáquico.